TOMOGRAFÍA COMPUTADA DE TÓRAX

HALLAZGOS:
Tráquea y bronquios permeables, de calibre normal. No se observan focos de condensación. Pequeños nódulos pulmonares sin variaciones. Foco de vidrio esmerilado basal derecho que estaba presente en el estudio anterior. Tenue patrón de atenuación en mosaico que podría estar en contexto de obstrucción de la vía aérea. Superficies pleurales normales, sin derrame. Aorta torácica y arteria pulmonar de calibre conservado. Corazón de tamaño normal. Calcificación en la válvula aórtica. Linfonodos hiliares y mediastínicos de tamaño normal. No se identifican lesiones óseas.

IMPRESIÓN:
Foco de vidrio esmerilado de aspecto inflamatorio basal derecho, inespecífico. Tenue patrón en mosaico que podría estar en contexto de obstrucción de la vía aérea distal. Resto del estudio sin cambios.